TC DE TÓRAX
HALLAZGOS: Persiste atelectasia del lóbulo medio visible en examen previo y la atelectasia subsegmentaria de língula. Resto del árbol traqueo bronquial principal permeable. Grandes vasos mediastínicos de trayecto y calibre normal. Catéter de quimioterapia en hemitórax izquierdo, cuyo acceso vascular es por subclavia izquierda y cuyo extremo distal se ubica en vena cava superior. Pulmones bien insuflados. Leve disminución de densidad de las opacidades reticulares y áreas de vidrio esmerilado descritas en examen previo. Persisten signos de fibrosis caracterizado por bronquioloectasias por tracción. No se observa derrame pleural. Leve regresión de tamaño de adenopatías mediastínicas. En particular la subcarinal descrita ha regresado de 18 mm a 14 mm. Corazón de tamaño normal.
IMPRESIÓN: Enfermedad pulmonar intersticial difusa con elementos de fibrosis, con leve disminución de elementos reticulares. Disminución de tamaño de adenopatías mediastínicas. Atelectasia completa del lóbulo medio, sin variaciones.